TC de tórax

Hallazgos:
Se observa contraste adecuado de la arteria pulmonar y sus ramas. No se observa defecto de llene sugerente de trombo. El tronco de la arteria pulmonar se observa de calibre dentro de rangos normales. Relación ventrículo derecho, ventrículo izquierdo menor a 1. Neumotórax bilateral de leve cuantía. En ambos pulmones se observa densidades reticulares, asociadas a bronquiectasias e imágenes de ocupación del espacio aéreo constituyendo foco de condensación en los segmentos superiores de los lóbulos inferiores y los segmentos apicales de ambos lóbulos inferiores. Derrame pleural de leve cuantía. Aorta descendente discretamente elongada en su porción proximal. Abundante placas ateromatosas calcificadas.

Impresión:
Examen negativo para tromboembolismo pulmonar. Fibrosis pulmonar. Neumotórax bilateral leve.